TC de tórax
Hallazgos: Adecuado contraste de arteria pulmonar y ramas principales. No se observa defectos de llene sugerentes de trombos. Tronco de la arteria pulmonar de calibre normal. Corazón de tamaño conservado con una relación VD-VI menor a 1. Aorta torácica de calibre normal, con algunas placas de ateroma parcialmente calcificadas parietales. Finas calcificaciones en el plano valvular aórtico. Linfonodos mediastínicos de tamaño normal. Vía aérea principal permeable. No se observa focos de condensación. Atelectasias subsegmentarias en los lóbulos inferiores. Nódulos pulmonares derechos calcificados, benignos. No se observa derrame pleural ni neumotórax. Pequeña hernia diafragmática posterior derecha con contenido adiposo. Signos de tiroidectomía izquierda.
Impresión: Examen sin evidencias de tromboembolismo pulmonar. Ateromatosis cálcica aórtica.